Hallazgos:
Árbol traqueo-bronquial principal permeable. Engrosamiento de paredes bronquiales lobares. Pulmón izquierdo presenta disminución de volumen asociado a distorsión en su arquitectura. Hiperinsuflación compensatoria del pulmón derecho. Ha aumentado el componente fibrótico del pulmón izquierdo, caracterizado por numerosas bronquiectasias y bronquiolectasias por tracción, se observan además áreas de panel en la base pulmonar. Zonas de retículo subpleural, bronquiectasias y bronquielectasias por tracción, junto a escasas áreas de vidrio esmerilado de predominio en la base pulmonar derecha. En el lóbulo superior derecho ha aumentado el componente reticular periférico respecto a estudio previo. Nódulos pulmonares de 3 mm en el segmento lateral del lóbulo medio y de 5 mm en el segmento superior del LID, sin cambios. Superficies pleurales y pericardio sin alteraciones. Corazón de tamaño normal. El tronco de la arteria pulmonar mide 32 mm, resto de grandes vasos mediastínicos de trayecto y calibre normales. No se observan linfonodos mediastínicos aumentados de tamaño. Esqueleto torácico sin lesiones traumáticas ni infiltrativas evidentes.

Impresión:
Enfermedad intersticial difusa con signos de progresión significativa de la fibrosis al comparar con estudio previo. Nódulos pulmonares sin cambios.